Informe de TC de tórax

Hallazgos:
Aorta torácica en su segmento ascendente de calibre aumentado, mide 42 mm de diámetro transverso maximo. Calcificaciones severas en la válvula aórtica. Medidas de la aorta: Segmento Medida (mm) Anillo valvular aórtico 25 Porción sinusal 40 Unión sino-tubular 30 Aorta ascendente proximal 41 X 42 Aorta ascendente distal 32 Arco aórtico transverso 25 Arco aórtico distal 21 Istmo 22 Aorta descendente 25 Aorta infradiafragmática 22 Aorta a la altura del tronco celíaco 23 Aorta a la altura de la arteria mesentérica superior 21 Aorta a la altura de las arterias renales 17 Aorta infrarrenal 15 No se observan calcificaciones en la aorta ascendente. Calcificación leve del arco aórtico. Troncos supraaórticos con secuencia de origen convencional, arterias subclavias permeables Tronco de la arteria pulmonar de 22 mm de diámetro. Corazón de tamaño normal. Linfonodos mediastínicos de tamaño normal. Superficies pleurales y pericardio sin alteraciones. Árbol traqueo-bronquial principal permeable. Pulmones adecuadamente insuflados, sin imágenes de condensación ni nódulos sospechosos. Leve enfisema paraseptal. Esqueleto torácico sin lesiones. Hallazgo incidental de nódulo suprarrenal izquierdo de 13 mm con densidad espontánea de 18 UH. Cálculo renal derecho. Dilatación arrosariada del segmento proximal del tronco celíaco.

Impresión:
Esclerosis calcificada de la válvula aórtica, dilatación de la aorta ascendente con diámetro máximo 42 mm. Nódulo indeterminado de la glándula suprarrenal izquierda. Litiasis renal derecha. Signos sugerente de displasia fibromuscular en tronco celíaco.